Informe de TC de tórax

Hallazgos:
Vía aérea principal permeable. Engrosamiento bronquial leve. Discreto engrosamiento septal liso bilateral. Opacidades nodulares en vidrio esmerilado en ambos lóbulos superiores e inferiores, con compromiso predominante a derecha, algunas de éstas con morfología de “árbol en brote”. Nódulo sólido de 5 mm en el segmento posterior del LSI (imagen 112). Atelectasias subsegmentarias basales bilaterales. No se observa derrame pleural ni pericárdico. Corazón de tamaño aumentado, con dilatación de ambas aurículas. Grandes vasos mediastínicos permeables, de calibre normal. El tronco de la arteria pulmonar mide 27 mm. Ateromatosis aórtica y de vasos supraaórticos. Adenopatías paratraqueales inferiores derechas de hasta 11 mm y algunos linfonodos subcarinales de hasta 14 mm. No se observan lesiones óseas traumáticas ni destructivas en esqueleto torácico. Fusión parcial de dos cuerpos vertebrales cervicales inferiores. Pequeño defecto diafragmático posterior derecho, con contenido adiposo, sin signos de complicación (hernia de Bochdalek). Ascenso de la unión esofagogástrica, fondo gástrico y tejido adiposo hacia el tórax a través de una hernia hiatal.

Impresión:
Opacidades nodulares en vidrio esmerilado que impresionan en contexto de bronquiolitis infecciosa. Cardiomegalia con dilatación biauricular y algunos signos que pueden traducir congestión. Ateromatosis aórtica y de vasos supraaórticos. Adenopatías paratraqueales inferiores derechas, que pueden ser de origen reactivo. Hernia hiatal.